Tomografía computada de tórax

Hallazgos:
Adecuado contraste de arteria pulmonar y ramas principales. No se observa defectos de llene sugerentes de trombos hasta el nivel segmentario. El tronco de la arteria pulmonar es de calibre normal, mide aproximadamente 26 mm. Corazón de tamaño conservado, con una relación ventrículo derecho - ventrículo izquierdo menor a uno. Leve cantidad de líquido pericárdico. Linfonodos mediastínicos de tamaño normal. Pequeño linfonodo hiliar derecho de 8 mm. Vía aérea principal permeable. No se observa imagen de condensación. Bandas atelectásicas en língula y lóbulos inferiores. No se observa derrame pleural significativo ni neumotórax. Fracturas costales bilaterales de aspecto antiguo.

Impresión:
Examen sin evidencias de tromboembolismo pulmonar.